Descripción de hallazgos: Árbol tráqueo-bronquial principal permeable. Quistes pulmonares bilaterales de contenido aéreo, de hasta 4 cm de diámetro Ambos campos pulmonares presentan numerosos nódulos algunos con calcificaciones excéntricas y bordes espiculados de distribución peribronquial, y extensos focos de ocupación del espacio aéreo de aspecto masiforme con calcificaciones irregulares internas en el lóbulo medio y la mayor en el lóbulo inferior izquierdo de 10 cm de diámetro. Con uso de contraste son levemente heterogéneas. Opacidades en vidrio esmerilado parcheadas distribuidas en ambos campos pulmonares en relación a las lesiones descritas. Adenopatías paratraqueales derechas de hasta 13mm. Trombosis de la vena braquiocefalica izquierda y parte de la vena cava superior, con circulación colateral a través de la vena intercostal superior izquierda, hacia la vena hemiacigos accesoria, así como también a través de las venas mamarias internas, pericardiofrénica y de la pared abdominal. Dilatación del tronco de la arteria pulmonar, la que mide 36mm. No se observa derrame pleural. Corazón de tamaño normal.
Impresión: La asociación de vidrio esmerilado, quistes pulmonares y nódulos calcificados es sugerente de amiloidosis pulmonar asociado a neumonia intersticial linfoidea (LIP). Condensaciones pulmonares masiformes compatibles con el antecedente de Linfoma. Dilatación del tronco de la arteria pulmonar, sugerente de hipertensión pulmonar. Trombosis de la vena cava superior y la vena braquiocefálica izquierda con desarrollo de circulación colateral según lo descrito.